TC de tórax
Descripción de hallazgos: Opacificación moderada de la arteria pulmonar. No se observan defectos de llene, sugerente de trombosis. Grandes vasos mediastínicos de calibre y trayecto normal. La aorta ascendente mide 26 mm y el tronco de la arteria pulmonar mide 26 mm. Corazón de tamaño normal, con adecuada relación ventrículo derecho - ventrículo izquierdo, menor a 1. Pericardio fino, sin derrame. No se observa linfonodos mediastínicos aumentados de tamaño. No se observan focos de condensación, derrame pleural ni neumotórax. No se observan nódulos de aspecto sospechoso. Atelectasia parcial de ambos lóbulos inferiores y una atelectasia segmentaria lingular inferior. Esqueleto óseo torácico sin lesiones destructivas. Cambios post quirúrgicos gástricos. Leve cantidad de líquido perihepático, con una burbuja, que puede estar en contexto post quirúrgico. Las imágenes en abdomen superior muestran una lesión sugerente de hematoma lateral al estómago, de aproximadamente 45 mm.
Impresión: Examen negativo para tromboembolismo pulmonar. Atelectasias bibasales. Leve cantidad de líquido perihepático.